Hallazgos: Corazón y grandes vasos del mediastino de calibre y trayecto normal. No se demostró adenopatías mediastínicas. Calcificación severa de las arterias coronarias y moderada del arco aórtico. Superficies pleurales, pericardio sin alteraciones. Pulmones bien insuflados, tráquea y bronquios centrales permeables. Leve compromiso intersticial pulmonar caracterizado por opacidad reticular fina, sin panal ni bronquiectasias por tracción. Hay un par de dilataciones bronquiectásicas aisladas en la región medial del lóbulo superior izquierdo sin engrosamiento parietal.
Impresión: Sin evidencia de diseminación torácica. Leve alteración intersticial del parénquima pulmonar, sin caracteres de especificidad. Ateromatosis aortocoronaria.